Hallazgos. Tráquea y bronquios de calibre normal, permeables. Leve enfisema paraseptal anterior en lóbulos superiores. No se identifica lesiones nodulares pulmonares sospechosas ni áreas de condensación. Área focal de vidrio esmerilado periférica en el lóbulo inferior derecho, que estaba presente en tomografía computada de abdomen de marzo de 2019. No hay evidencias de derrame pleural. Corazón de tamaño normal. Calcificación en anillo valvular mitral y en plano valvular aórtico. Arteria pulmonar de mayor calibre, mide 31 mm. Aorta de calibre normal, con placas ateroma calcificadas en las paredes. Troncos vasculares supraaórticos con ateromatosis cálcica, de calibre normales. No se identifica adenopatías en mediastino. No se han agregado lesiones óseas. Fractura flexocompresiva en cuerpo vertebral de L1, sin cambios. No se identifica lesiones óseas destructivas. Cambios degenerativos de la columna dorsal e incurvación escoliótica de columna dorsolumbar de convexidad izquierda.

Impresión:
Dilatación de la arteria pulmonar. Leve enfisema pulmonar. Ateromatosis aortocoronaria. Área de vidrio esmerilado en el lóbulo inferior derecho, inespecífica, pudiera ser de origen inflamatorio. Fractura del cuerpo vertebral L1, de aspecto degenerativo.